Tomografía computada de tórax
Hallazgos: Árbol traqueobronquial principal permeable. Algunas impactaciones mucosas en bronquiolos subsegmentarios apicales derechos. Enfermedad pulmonar intersticial caracterizada por opacidades reticulares y bronquiectasias - bronquiolectasias por tracción de predominio sub pleural y distribución heterogénea, con discreto gradiente ápico basal y tenue vidrio esmerilado en las zonas descritas. No presenta panalización. Trazas de enfisema centrolobulillar y paraseptal. No se observan focos de condensación ni nódulos pulmonares mayores a 5 mm. Grandes vasos mediastínicos de trayecto y calibre habitual. Ateromatosis cálcica aórtica y de vasos supraaórticos. Corazón de tamaño normales, sin derrame pericárdico. Adenopatía paratraqueal superior derecha de 11 mm y paratraqueal inferior derecha de 10 mm. Pequeñas calcificaciones en el tejido mamario izquierdo. Sin lesiones óseas de aspecto agresivo. Hemangiomas de los cuerpos vertebrales de T6 y T10.
Impresión diagnóstica: Enfermedad pulmonar intersticial fibrosa, con patrón de probable UIP. Trazas de enfisema centrolobulillar y enfisema paraseptal leve.